TOMOGRAFÍA COMPUTADA DE TÓRAX

DESCRIPCIÓN DE HALLAZGOS:
Examen limitado por artefacto de movimiento respiratorio y cardiaco. Traquea y bronquios principales permeables. Ocupación por contenido hipodenso del bronquio para el lóbulo inferior derecho. Han disminuido las opacidades bilaterales en vidrio esmerilado y se ha agregado focos de condensación y atelectasia en el segmento lateral del lóbulo medio, basales del lóbulo inferior derecho y basal posterior del lóbulo inferior izquierdo. El nódulo descrito en el segmento anterior del lóbulo superior derecho, no presenta cambios significativos. No se observa derrame pleural. Se ha reabsorbido el derrame pericárdico. El resto del examen no muestra cambios significativos para consignar Ha aparecido leve ascitis.

IMPRESIÓN DIAGNÓSTICA:
Disminución de las opacidades bilaterales en vidrio esmerilado y aparición de focos de condensación y atelectasia bibasales, mayor a derecha. Nódulo pulmonar derecho sin cambios. Leve ascitis.